Informe de TC de tórax
Hallazgos: El nódulo cavitado del LSI se observa actualmente como pequeña imagen quística de pared fina de 5 mm (im 37). Nódulo sólido subpleural cavitado del LSD, de 4 mm, sin cambios (im 42). Pequeños nodulos por impactación mucosa de via aérea periférica. No se observa derrame pleural. Catéter de quimioterapia con su extremo distal en VCS. No se observa adenopatías mediastínicas ni hilares. Bocio, sin cambios. Resto del examen sin cambios significativos.
Impresión: Estabilidad de los nódulos pulmonares en control. Opacidades focales irregulares, asociadas a leve vidrio esmerilado parchado, posiblemente en contexto de reacción a drogas.